Hallazgos:
Árbol traqueo-bronquial principal permeable. Opacidades en vidrio esmerilado de distribución perihiliar y en las zonas de declive en forma bilateral, asociado a áreas de engrosamiento septal. Enfisema centrolobulillar bilateral de predominio apical. No se observan imágenes de condensación ni nódulos mayores de 3 mm. Derrame pleural bilateral, mayor a derecha, asociado a mínimas atelectasias bibasales pasivas. Opacidades nodulares en la cisura mayor derecha que puede corresponder a derrame. Placas pleurales calcificadas posteriores izquierdas, la mayor de 10 mm. Corazón de tamaño normal. No se observa derrame pericardico. Tronco de la arteria pulmonar mide 34 mm de diámetro. Resto de los grandes vasos mediastinicos son de trayecto y calibre normales. Calcificaciones parietales de la aorta y sus ramas supraaórticas y coronarias. No se observan linfonodos mediastinicos aumentados de tamaño Fracturas costales antiguas derechas.

Impresión diagnóstica:
Hallazgos sugerentes de edema pulmonar. Derrame pleural bilateral leve. Dilatación del tronco de la arteria pulmonar sospechoso de hipertensión pulmonar. Enfisema centrolobulillar bilateral Ateromatosis calcificada aortocoronaria.